Hallazgos: Árbol traqueo-bronquial principal permeable. No observan focos de condensación. Pequeños nódulos pulmonares de hasta 6 mm, sin cambios al comparar con estudio anterior. No han aparecido otros nódulos. Mínimo enfisema centrolobulillar. Superficies pleurales y pericardio sin alteraciones. No se observan linfonodos mediastínicos mayores a 10 mm. Corazón de tamaño normal. Grandes vasos mediastínicos de trayecto y calibre normales. Placas ateromatosas calcificadas en la aorta. Esqueleto torácico sin lesiones óseas destructivas. Cambios quirúrgicos en la mama izquierda.
Impresión diagnóstica: Pequeños nódulos pulmonares estables.